INFORME DE TC DE TÓRAX

HALLAZGOS:
Vía aérea principal permeable. Múltiples focos de condensación y vidrio esmerilado parcheados en todos los lóbulos pulmonares de predominio periférico y en lóbulos inferiores. No se identifican nódulos sospechosos. Sin derrame pleural ni neumotórax. Arteria pulmonar y sus ramas permeables y de calibre normal. Corazón de tamaño levemente aumentado, no se identifica derrame pericárdico. Grandes vasos mediastínicos de calibre normal. Pequeñas adenopatías mediastínicas.

IMPRESIÓN:
Neumonía multifocal con patrón altamente sugerente de COVID-19. Negativo para embolia pulmonar.